TC DE TÓRAX

HALLAZGOS:
Árbol tráqueo-bronquial principal permeable. No se observa imágenes de condensación ni nódulos pulmonares sospechosos. Pequeño nódulo de 3 mm en segmento apical del lóbulo superior derecho (imagen 46). No se observa derrame pleural. Grandes vasos mediastínicos de trayecto y calibre normales. No se observa linfonodos mediastínicos aumentados de tamaño. Corazón de tamaño normal. Disminución difusa de la densidad hepática.

IMPRESIÓN:
Esteatosis hepática difusa. Resto del examen sin hallazgos significativos.